INFORME DE TC DE TÓRAX

HALLAZGOS:
Arbol traqueo-bronquial principal permeable. En el parénquima pulmonar se observa un patrón reticular interlobulillar, asociado a bronquioloectasias por tracción, principalmente en segmentos basales posteriores de ambos lóbulos inferiores, lóbulo medio y língula, además de algunas áreas de vidrio esmerilado. Se aprecian además algunos nódulos centrolobulllares en segmento anterior de LSI. Enfisema paraseptal y centrolobulillar principalmente ubicados en segmentos basales posteriores de ambos lóbulos inferiores. Nódulo sólido, de 6 mm, en el segmento superior del lóbulo inferior derecho (imagen 78), y un nódulo sólido de 5 mm de base pleural, en el segmento lateral del lóbulo medio (imagen 78), de aspecto benigno. Superficies pleurales y pericardio sin alteraciones. Corazón de tamaño normal. Grandes vasos mediastínicos de trayecto y calibre normales. Placas ateromatosas calcificadas marginales de arco aórtico y aorta descendente. No se observan linfonodos mediastínicos aumentados de tamaño. Hernia hiatal con ascenso del fondo gástrico. Esqueleto torácico sin lesiones destructivas. Se observan lesiones hepáticas hipodensas, en el segmento II, IVA y VI, de carácter inespecífico en este estudio sin contraste.

IMPRESIÓN DIAGNÓSTICA:
Enfermedad pulmonar difusa con escasos elementos de fibrosis. Entre sus diagnósticos diferenciales debe plantearse DIP o NSIP. Enfisema paraseptal y centrolobulillar escaso. Ateromatosis cálcica aórtica. Hernia hiatal. Lesiones hipodensas hepáticas.